Informe de TC de tórax
Descripción de hallazgos: Examen limitado por artefacto de movimiento respiratorio. Se logra adecuada opacificación de la arteria pulmonar, la que es de calibre normal a nivel de su tronco principal ( 28mm). No se observa defectos de llene endoluminales sugerentes de trombos. Cateter con extremo distal en arteria pulmonar derecha. Traquea y bronquios principales permeables. Tubo endotraqueal a 3cm de la carina. Pulmones regularmente insuflados. Opacidades parenquimatosas en ambos lóbulos inferiores y en menor medida en el lóbulo medio y superior derecho, de predominio en los segmentos posteriores. Asociado a múltiples pequeñas áreas en vidrio esmerilado, mayores a derecha. Derrame pleural bilateral de moderada cuantía, con atelectasias bibasales. No se observa neumotórax. Corazón aumentado de tamaño. No hay derrame pericardico. Incidentalmente se observa moderada a severa dilatación de la vía biliar. El colédoco mide aproximadamente 18mm. No se observa los segmentos distales.
Impresión diagnóstica: Examen sin evidencias de tromboembolismo pulmonar. Derrame pleural bilateral de moderada cuantía con atelectasia/condensación de ambas bases pulmonares. Focos de relleno alveolar y áreas en vidrio esmerilado bilaterales. Cardiomegalia. Dilatación de la vía biliar que se sugiere estudiar dirigidamente.